Informe de TC de tórax

Hallazgos:
Tráquea y bronquios principales permeables. Estructuras vasculares mediastínicas de calibre normal. Como variante anatómica se observa arteria subclavia derecha aberrante con trayecto retro esofágico. No se observa linfonodos mediastínicos aumentados de tamaño. Corazón de tamaño normal. Pericardio fino. Numerosos nódulos subsólidos en ambos pulmones (al menos 10), el mayor de 8 mm en el segmento apical de lóbulo superior derecho (imagen 73).

Impresión diagnóstica:
Nódulos pulmonares subsólido bilaterales. No es posible precisar si corresponden a lesiones primarias pulmonares (en el espectro hiperplasia adenomatosa atípica - adenoCa IS) o implantes secundarios.